Tomografía computada de tórax
Descripción de hallazgos: Arbol traqueobronquial principal permeable. Arteria pulmonar de calibre y trayecto conservado. Mide hasta 26 mm. Aorta elongada, con leve dilatación de la porción descendente. Ateromatosis de aorta y arterias coronarias. Pulmones adecuadamente insuflados sin imágenes de condensación. Leve enfisema paraseptal y centrolobulillar de predominio en lóbulos superiores. Nódulo pulmonar sólido de 5 mm en el segmento basal lateral del lóbulo inferior derecho. Nódulo pulmonar sólido de 4 mm en el segmento ápico-posterior del lóbulo superior izquierdo. Nódulo sólido pulmonar de 4 mm en el segmento lateral del lóbulo medio. Nódulo pulmonar calcificado de 7 mm pericisular del lóbulo medio. Linfonodos mediastínicos calcificados, de tamaño menor de 10 mm. No se observa derrame pleural ni neumotórax. Corazón aumentado de tamaño. No se observa derrame pericárdico. Suturas de esternotomía continuas. Puentes coronarios. Espondilosis dorsal. Nódulos tiroideos.
Impresión diagnóstica: Nódulos pulmonares de características indeterminadas. Leve enfisema paraseptal y centrolobulillar. Ateromatosis aórtica y coronaria. Nódulos tiroideos.